Informe de TC de tórax

Hallazgos:
Artefacto de movimiento respiratorio, lo que degrada la calidad de imagen. Árbol traqueo-bronquial principal permeable. No se observa imágenes de condensación. Ha aumentado la atelectasia parcial basal derecha y parcial del lóbulo medio. Atelectasia parcial basal izquierda. Derrame pleural bilateral de carácter leve, mayor a izquierda. Pericardio sin alteraciones. Corazón de tamaño normal. Grandes vasos mediastínicos de trayecto y calibre normales. No se observa linfonodos mediastínicos aumentados de tamaño. Esqueleto torácico sin lesiones traumáticas ni destructivas. Sonda enteral avanzada a abdomen. Leve aumento de tamaño del lóbulo tiroideo derecho, con un nódulo hipodenso con una calcificación gruesa en su interior, sin cambios. Catéter yugular derecho con extremo distal insinuado derecha.

Impresión:
Atelectasias bibasales y del lóbulo medio, mayores que en examen previo. Aumento del derrame pleural bilateral, de carácter leve, mayor a izquierda. Bocio leve.